TC DE TÓRAX
HALLAZGOS: Enfisema pulmonar severo. Pequeña opacidad nodular de forma irregular en el segmento anterior del lóbulo superior derecho que no era evidente en estudio previo, probablemente un foco inflamatorio neumónico. Persisten algunas calcificaciones pleurales a izquierda, pero ya no es visible el derrame pleural y ha disminuido la opacidad parenquimatosa asociada. Aorta y arteria pulmonar de calibre dentro de límites normales. Corazón de tamaño normal. Calcificaciones aórticas y coronarias. No observo derrame ni engrosamiento pericárdico. Ganglio paratraqueal inferior, con hilio adiposo conservado, el cual mide 10 mm y no ha variado significativamente respecto a control previo.
IMPRESIÓN DIAGNÓSTICA: Resolución derrame pleural izquierdo. Se ha hecho evidente un pequeño foco parenquimatoso en el segmento anterior del lóbulo superior derecho, probablemente un foco neumónico. Ateromatosis aórtica coronaria.